Hallazgos: Vía aérea principal permeable. No se observa imágenes de condensación. No se observa derrame pleural. Grandes vasos mediastínicos de calibre conservado. Placas de ateromas parcialmente calcificadas parietales aórticas. Corazón aumentado de tamaño. Linfonodos mediastínicos de tamaño normal.
Impresión: Cardiomegalia. Ateromatosis cálcica aórtica.